Descripción de hallazgos:
Árbol tráqueo-bronquial principal permeable. Grandes vasos mediastínicos de calibre normal. Arteria carótida común izquierda se origina del tronco braquiocefálico, como variante anatómica. El tronco de la arteria pulmonar mide 25 mm, la aorta ascendente mide 28 mm y la aorta descendente mide 24 mm. Pulmones bien insuflados, sin sombras de condensación. Nódulos pulmonares bilaterales ubicados en los siguientes segmentos: · Basal lateral LID: 6.4 mm y otro de 4,4 mm. · Apico posterior LSI, adosado a la superficie pleural: 4 mm. · Basal anteromedial LII: 4 mm. · Basal lateral LII: 5 mm. No se observa derrame pleural. No se observa linfonodos mediastínicos aumentados de tamaño. Corazón de tamaño normal.

Impresión:
Nódulos pulmonares bilaterales de naturaleza indeterminada. Se sugiere controlar.